Hallazgos:
Árbol traqueo-bronquial principal permeable. No se observa imágenes de condensación. Pequeño nódulo calcificado en el segmento anterior de lóbulo superior izquierdo, sin variación con respecto a estudios previo. Superficies pleurales y pericardio sin alteraciones. Corazón de tamaño normal. Grandes vasos mediastínicos de trayecto y calibre normales. No se observan linfonodos mediastínicos aumentados de tamaño. Esqueleto torácico sin lesiones traumáticas ni infiltrativas evidentes.

Impresión:
Control cáncer de colon, sin evidencia de diseminación intratorácica.